TC de tórax
Hallazgos: Árbol traqueo bronquial principal permeable. Pulmones bien insuflados, sin imágenes de condensación ni nódulos. No se observa derrame pleural ni neumotórax. Vasos mediastínicos de calibre normal, la aorta ascendente mide 26 mm y la arteria pulmonar a nivel su tronco mide 24 mm. Tejido tímico remanente, con mayor desarrollo a nivel del arco aórtico. No se observan linfonodos mediastínicos aumentados de tamaño en este estudio. Han regresado las adenopatías visibles previamente. Ha aparecido una lesión nodular hipodensa en el lóbulo tiroideo derecho de 7 mm. Ha regresado la imagen de partes blandas paravertebral bilateral. Calcificación del disco intervertebral D9 - D10, de aspecto inespecífico. Pequeño cálculo renal en el grupo caliciario superior de 2 mm, no obstructivo.
Impresión: Regresión de las adenopatías mediastínicas y el componente de partes blandas paravertebral. Regresión del derrame pleural. Pequeño nódulo tiroideo derecho.